Informe de TC de tórax

Hallazgos:
Adecuada opacificación de la arteria pulmonar y sus ramas, no identificando defectos de llene sugerentes de trombos. Tronco arterial pulmonar de calibre conservado, mide 19 mm. Restantes grandes vasos mediastínicos de calibre y trayecto conservados. Corazón de tamaño normal, con adecuada relación entre las cámaras ventriculares. No se identifica derrame pericárdico ni pleural. Vía aérea principal permeable. Múltiples pequeños focos de condensación y otros en vidrio esmerilado, ubicados predominantemente en el lóbulo superior e inferior derechos. Se asocia a pequeñas densidades nodularas centrolobulillares, algunos con disposición "en árbol en brote", de similar distribución. Dos nódulos calcificados derechos, benignos. Atelectasias subsegmentarias basales posteriores. No se identifica adenopatías mediastínicas. Algunos linfonodos hiliares derechos de hasta 9 mm. Sonda enteral con extremo distal en fondo gástrico. Vía venosa subclavia derecha con extremo distal en aurícula derecha. Fractura del cuerpo vertebral L1, con acuñamiento anterior y hundimiento de la plataforma superior, con extensión del rasgo de fractura hacia el muro posterior, sin retropulsión significativa de sus fragmentos. Dos tornillos de osteosíntesis en el aspecto antero inferior de la glenoides de escápula derecha.

Impresión:
Estudio sin evidencia de tromboembolismo pulmonar. Pequeños focos de condensación, en vidrio esmerilado y opacidades centrolobulillares pulmonares derechas, de aspecto inflamatorio infeccioso. Fractura por aplastamiento del cuerpo vertebral L1.